TC de tórax
Descripción de hallazgos: Árbol tráqueo-bronquial principal permeable. Grandes vasos mediastínicos de trayecto y calibre normal. Enfisema de predominio paraseptal en los lóbulos superiores, con bulas apicales. Nódulo en segmento apical del LSD, de aproximadamente 29 x 23mm en sus ejes axiales mayores, de bordes irregulares, heterogéneo, con calcificaciones internas, broncograma aéreo, y contacto con pleura a posterior. Bula anexa lateral. Sin cambios significativos con respecto a estudio previo. No se observa derrame pleural. Linfonodos subcarinal e hiliares derechos con calcificaciones, presentes en estudio previo y sin cambios. Nódulo sólido mediastínico anterior, de 10mm, que contacta lateralmente a pleura mediastínica, sin cambios con respecto a estudio previo. Corazón de tamaño normal. No se observan lesiones óseas.
Impresión: Opacidad nodular pulmonar apical derecha sugerente de corresponder a cambios cicatriciales secuelares, sin cambios al comparar con examen anterior. Nódulo de mediastino anterior, que puede corresponder a una adenopatía o una lesión tímica, también sin variaciones. Enfisema pulmonar.